Informe de TC de tórax

Hallazgos:
Tráquea y bronquios principal permeables. Bronquiectasias cilíndricas bilaterales, mayores en segmento superior del lóbulo inferior izquierdo. No se identifican áreas de condensación ni nódulos pulmonares sospechosos. Atelectasias subsegmentaria en lóbulo superior izquierdo y segmento superior del lóbulo inferior izquierdo. Pericardio sin alteraciones. Distancia mínima del borde posterior del esternón a la pared del VD de 8 mm. No se observa derrame pleural. Pequeña hernia de Bochdalek posterolateral derecha. Corazón de tamaño normal. Severa calcificación del plano valvular aórtico, con score de calcio valvular de 2013 UA. Calcificación en arterias coronarias, con Score de calcio de 11,8 UA. Aorta de calibre y trayecto normales, con calcificaciones parietales en porción sinusal, arco y aorta descendente. No se observan calcificaciones en aorta ascendente. Troncos vasculares supraaórticos de calibre y configuración habitual, con mínima calcificación en origen de arteria subclavia izquierda. No se identifican adenopatías en mediastino. Esqueleto torácico sin lesiones destructivas.

Impresión diagnóstica:
Severa esclerosis valvular aórtica. Ateromatosis aortocoronaria, sin placas calcificadas en aorta ascendente. Bronquiectasias.